Informe de TC de tórax

Hallazgos:
Árbol tráqueo bronquial de calibre normal y permeable. Volúmenes pulmonares conservados, no hay imágenes de condensación ni masas. No hay derrame pleural ni neumotórax. Corazón de tamaño normal, sin derrame pericárdico. Aorta, troncos supra aórticos y arteria pulmonar permeables, de calibre normal. No observo linfonodos mediastínicos mayores de 10 mm.

Impresión:
Examen dentro de límites normales.